Tomografía computada de tórax

Hallazgos:
Tráquea y bronquios principales permeables. En el parénquima pulmonar no se observan nódulos ni signos de compromiso intersticial. En el segmento lateral del lóbulo inferior derecho se observa un área de pequeñas lesiones quísticas subpleurales, de aspecto residual. Superficies pleurales sin alteración. Ateromatosis aórtica. Corazón de tamaño normal. Linfonodos mediastínicos de tamaño conservado. Clips quirúrgicos en la región mamaria derecha. Fractura costal derecha consolidada.

Impresión diagnóstica:
Examen sin hallazgos sugerentes de diseminación secundaria intratorácica.